TC de tórax
Descripción de hallazgos: Árbol traqueo-bronquial principal permeable. Pulmones adecuadamente insuflados, sin imágenes de condensación ni nódulos. Pequeñas atelectasias subsegmentarias en lóbulo medio y língula inferior. Superficies pleurales y pericardio sin alteraciones. Corazón de tamaño normal. Grandes vasos mediastínicos de trayecto y calibre normales. Placas de ateroma calcificadas del arco aórtico. No se observan linfonodos mediastínicos aumentados de tamaño. Cambios degenerativos de la columna dorsal, sin lesiones óseas destructivas.
Impresión diagnóstica: Examen sin evidencias de diseminación del primario conocido. Ateromatosis aórtica.